TC DE TÓRAX
HALLAZGOS: Árbol traqueo-bronquial principal permeable. Pulmones hipoinsuflados. No se observa imágenes de condensación ni nódulos sospechosos. Atelectasias subsegmentarias en los segmentos basales posteriores asociado a opacidad pulmonar en vidrio esmerilado difusa. Quiste aéreo en el segmento basal posterior del LII. Derrame pleural laminar bilateral. Pericardio sin alteraciones. Corazón de tamaño normal. Grandes vasos mediastínicos de trayecto y calibre normales. Placas calcificadas en el cayado aórtico. No se observan linfonodos mediastínicos aumentados de tamaño. Esqueleto torácico sin lesiones infiltrativas. Catéter venoso yugular derecho con extremo distal en VCS.
IMPRESIÓN: Derrame pleural laminar bilateral. Atelectasias subsegmentarias. Ateromatosis aortica.